TC de tórax

Hallazgos:
Tráquea y bronquios principales permeables, de calibre normal. Pulmones adecuadamente insuflados. En el lóbulo superior derecho se identifica un foco de condensación asociado a halo en vidrio esmerilado y engrosamiento septal con algunas escasas zonas periféricas en patrón en "crazy-paving". Enfisema centrolobulillar de predominio en lóbulos superiores moderado. Atelectasia subsegmentaria de segmentos basales posteriores a derecha. No se observa derrame pleural ni neumotórax. Adenopatías paratraqueales de hasta 11 mm. Corazón de tamaño normal. Sin derrame pericárdico. Grandes vasos mediastínicos de trayecto y calibre normal. Placas de ateromatosis calcificadas aórticas, de vasos supraaórticos y coronarios. Esqueleto torácico sin lesiones infiltrativas ni traumáticas evidentes. Cambios degenerativos de columna dorsolumbar.

Impresión:
Foco de condensación en el lóbulo superior derecho de probable etiología inflamatorio-infecciosa. Hallazgos sin características típicas de neumonia por covid-19. Adenopatías mediastínicas. Ateromatosis aortocoronaria y de vasos supraaórticos.